TC DE TÓRAX

DESCRIPCIÓN DE HALLAZGOS:
Árbol tráqueo-bronquial principal permeable, con algunas secreciones bronquiales. Dilatación del tronco de la arteria pulmonar, mide 30 mm. Origen de la arteria carótida común izquierda del tronco braquiocefálico izquierdo como variante anatómica. Resto grandes vasos mediastínicos de trayecto y calibre normal. Calcificaciones parietales de aorta, troncos supraaórticos y arterias coronarias. Pulmones con focos de condensación y atelectasias parciales de ambos lóbulos inferiores mayor a izquierda. Bandas parenquimatosas densas en ambos lóbulos superiores, con calcificaciones en su espesor, de aspecto residual. Derrame pleural bilateral, de leve a moderada cuantía, mayor a izquierda. No se observan linfonodos mediastínicos aumentados de tamaño. Adenopatias hiliares bilaterales de 11 mm de diámetro aproximadamente, Corazón aumentado de tamaño, con leve derrame pericárdico. Vía venosa subclavia derecha con extremo en vena cava superior. Sonda enteral con extremo infradiafragmático.

IMPRESIÓN:
Derrame pleural bilateral, mayor a izquierda, asociado a atelectasias parciales de ambos lóbulos inferiores. Cardiomegalia. Derrame pericárdico leve. Ateromatosis aorto-coronaria.